Descripción de hallazgos:
Tráquea y bronquios principales permeables. No observo focos de consolidación. Finas opacidades centro lobulillares asociadas a bronquiectasias de pequeño tamaño en la periferia del lóbulo inferior derecho, probablemente impactación mucosa bronquial. Foco nodular en vidrio esmerilado en la región central del lóbulo superior izquierdo, de aproximadamente 10 mm. No observo nódulos pulmonares sospechosos. No hay derrame pleural ni pericárdico. En el mediastino no se demostró adenopatías, corazón y grandes vasos de calibre y trayecto normal, calcificaciones y marcada ectasia de la arteria coronaria derecha. Calcificaciones de la aorta torácica. No observo lesiones sospechosas en la estructura ósea del tórax.

Impresión diagnóstica:
Pequeño foco en vidrio esmerilado de lóbulo superior izquierdo, probablemente origen inflamatorio-infeccioso. Imágenes nodulares en el lóbulo inferior derecho con aspecto de impactación mucosa bronquiolar. Ateromatosis aórtica, coronaria, ectasia de la arteria coronaria derecha.